Informe de TC de tórax

Hallazgos:
Árbol traqueo-bronquial principal permeable. Pulmones sin imágenes de condensación. Atelectasia completa del lóbulo inferior derecho y atelectasias parciales del lóbulo inferior izquierdo y lóbulo medio. Algunas tenues opacidades en vidrio esmerilado perihiliares bilaterales, inespecíficas. No se observan nódulos sospechosos en el parénquima visible. Derrame pleural bilateral, leve a izquierda y de moderada a severa cuantía a derecha, sin signos de organización, con densidad de agua. Corazón de tamaño normal. Pericardio sin alteraciones. Grandes vasos mediastínicos de calibre normal. No se observa linfonodos mediastínicos aumentados de tamaño. Esqueleto torácico sin lesiones destructivas ni infiltrativas evidentes. Tiroides de tamaño normal, con un nódulo hipodenso de 10 mm en el lóbulo derecho.

Impresión diagnóstica:
Derrame pleural bilateral, de moderada a severa cuantía a derecha, considerar urotórax. Leve derrame pleural izquierdo. Atelectasia de lóbulos inferiores y lóbulo medio. Nódulo tiroideo derecho.